Tomografía computada de tórax

Descripción de hallazgos:
Árbol traqueo-bronquial principal permeable. Dilatación bronquial en el lóbulo inferior derecho en relación a banda cicatricial. No se observa focos de condensación. Nódulos sólidos de hasta 4 mm en el lóbulo superior izquierdo, lóbulo superior e inferior derechos, calcificados, benignos. No se observan nódulos sospechosos. Leve enfisema centrolobulillar y paraseptal. Superficies pleurales y del pericardio sin alteraciones. Corazón tamaño normal. Grandes vasos mediastínicos de calibre conservado. Placas de ateroma calcificadas aórticas y vasos supraaórticos. No se observan linfonodos mediastínicos mayores de 10 mm. Nódulo tiroideo izquierdo de 8 mm. El esqueleto torácico no se observan lesiones óseas destructivas. Fracturas antiguas del cuarto al quinto arco costal anterior derecho y en el tercer y cuarto arco costal izquierdo. Hernia bilateral de Bochdalek con contenido adiposo.

Impresión:
Cáncer gástrico resecado, sin signos de diseminación torácica. Leve enfisema centrolobulillar y paraseptal. Ateromatosis aórtica. Nódulo tiroideo izquierdo.